TC DE TÓRAX
HALLAZGOS: Vía aérea central permeable. Opacidades periféricas en vidrio esmerilado que comprometen todos los lóbulos pulmonares, que comprometen aproximadamente el 30-40% del parénquima pulmonar. En lóbulos inferiores se asocian a bandas parenquimatosas de distribución en arcadas con respeto subpleural. Nódulo sólido poligonal de 9 mm pericisural izquierdo, sugerente de linfonodo intrapulmonar reactivo. Superficies pleurales y pericardio sin alteraciones. Corazón de tamaño normal. Grandes vasos mediastínicos de trayecto y calibre normal. No se observa adenopatías mediastínicas. Tampoco de identifica lesiones óseas de aspecto agresivo.
IMPRESIÓN: Hallazgos pulmonares altamente sugerentes de neumonía por COVID-19, con algunas características imagenológicas descritas en neumonía organizada.